Hallazgos:
Artefacto por movimiento respiratorio. Tráquea y bronquios de calibre normal, permeables. No se identifica áreas de condensación ni signos de enfermedad pulmonar difusa. Tampoco se observa nódulos pulmonares de aspecto sospechoso. Enfisema pulmonar paraseptal y centrolobulillar moderado. No se observa de derrame pleural. Corazón de tamaño normal. Calcificación en arterias coronarias y en válvula aórtica. Arteria pulmonar de calibre normal. Aorta de calibre y trayecto normales, con placas de ateroma calcificada la pared. Nódulo tiroideo izquierdo hipodenso de 23 mm, con extensión al mediastino superior, impronta la pared lateral izquierda de la tráquea. No se identifican lesiones óseas. Osteopenia difusa. Cambios degenerativos de la columna dorsal.

Impresión:
Moderado enfisema pulmonar. Ateromatosis aortocoronaria. Nódulo tiroideo izquierdo.